Tomografía computada de tórax
Hallazgos: Examen técnicamente adecuado, con buena opacificación de la arteria pulmonar y sus ramas. No se observan defectos de llene en el árbol arterial pulmonar compatibles con trombos. Tronco de la arteria pulmonar de 33 mm de diámetro, sin cambios. Aorta torácica de calibre normal. Placas cálcicas parietales aórticas y en troncos supraaórticos. Leve dilatación del VD, con relación VD/VI conservada. Leve derrame pericárdico, de similar cuantía. Calcificaciones coronarias. No se observan linfonodos mediastínicos aumentados de tamaño. Superficies pleurales y pericardio sin alteraciones. Árbol traqueo-bronquial principal permeable. Elevación del hemidiafragma derecho, sin cambios. No se observa imágenes de condensación ni nódulos. Bandas atelectásicas bibasales. Resolución del bocio nodular. Calcificación mamaria derecha sin cambios. Esqueleto torácico sin lesiones de aspecto agresivo.
Impresión: Sin evidencia de tromboembolismo pulmonar. Dilatación del tronco de la arteria pulmonar, estable. Leve dilatación del ventrículo derecho. Leve derrame pericárdico, de similar cuantía. Ateromatosis aortocoronaria y supraaórtica.